Tomografía computada de tórax
Hallazgos: Vía aérea central permeable. No se identifican imágenes de condensación. Bandas parenquimatosas subpleurales bilaterales, de aspecto residual. No se observan nódulos pulmonares de aspecto sospechoso. No se observa derrame pleural. Pericardio sin alteraciones. Grandes vasos mediastínicos de calibre conservado. Defectos de llene central desde la bifurcación de tronco de la arteria pulmonar, con extensión hacia las ramas principales derecha e izquierda, arterias lobares para ambos lóbulos inferiores y ramas para algunos segmentos del lóbulo superior derecho, lóbulo medio, inferior derecho y língula. Leve engrosamiento septal liso, posiblemente congestivo. Corazón aumentado de tamaño, con relación VD /VI que impresiona mayor a 1 y dilatación auricular derecha. Tenues calcificaciones en vasos coronarios. Adenopatías mediastínicas paraaórticas de hasta 11 mm. Aorta torácica de calibre conservado, con algunas placas ateromatosas hipodensas. Como variante anatómica la carótida común izquierda nace del tronco arterioso braquiocefálico. Esqueleto torácico sin lesiones de aspecto destructivo evidentes. Incurvación escoliótica y cambios degenerativos de la columna dorsal. Glándula tiroides con nódulos hipodensos en istmo. Reservorio quimioterapia región pectoral izquierda, con extremo distal del catéter en tronco venoso braquiocefálico.
Impresión: Tromboembolismo pulmonar central y segmentario bilateral de aspecto reciente, con signos sugerentes de sobrecarga ventricular derecha. Adenopatías mediastínicas paraaórticas. Ateromatosis aortocoronaria.